Hallazgos: Vía aérea central permeable. Algunos fenómenos de implantación mucosa. Pequeño foco de condensación periférico de patrón heterogéneo en el segmento basal posterior del lóbulo inferior izquierdo. Atelectasias subsegmentarias en língula y lóbulos inferiores. Algunos nódulos pulmonares bilaterales, el mayor de 6 mm en segmento basal lateral del lóbulo inferior izquierdo de aspecto benigno. Quiste pulmonar del segmento medial del lóbulo medio de 25 mm. Leve derrame pleural izquierdo y laminar a derecha. Aorta permeable y de calibre conservado, con algunas placas de ateromas parietales parcialmente calcificadas. Tronco de la arteria pulmonar mide 30 mm. Defectos de llene de ramas arteriales pulmonares para los segmentos apical y anterior del lóbulo superior derecho, anterior del lóbulo superior izquierdo y segmentos basales del lóbulo inferior izquierdo, compatibles con trombos. Corazón de tamaño levemente aumentado, con una relación VD/VI menor a 1. Linfonodos mediastínicos e hiliares de tamaño normal. Severa dilatación del esófago, con contenido alimentario en el lumen, el cual desplaza la aurícula izquierda hacia anteroinferior. Cambios post quirúrgicos en esófago distal.
Impresión: Hallazgos compatibles con tromboembolismo pulmonar segmentario bilateral, sin signos de sobrecarga ventricular derecha. Foco de condensación periférico del lóbulo inferior izquierdo que puede corresponder a infarto pulmonar. Leve derrame pleural izquierdo y laminar derecho. Severa dilatación de esofágica compatible con acalasia. Ateromatosis cálcica aórtica y de arterias coronarias.